Hallazgos: Árbol traqueo- bronquial principal permeable. Mínimas bronquiectasias cilíndricas bilaterales, y pequeñas atelectasias subsegmentarias, especialmente en el lóbulo superior izquierdo y lóbulo medio. No se observan focos de condensación ni nódulos sospechosos. Superficies pleurales sin alteraciones. Corazón de tamaño normal. Leve cantidad de líquido pericárdico. Grandes vasos mediastínicos de trayecto y calibre normales. No se observa linfonodos mediastínicos aumentados de tamaño. Esqueleto torácico sin lesiones traumáticas ni destructivas.
Impresión: Mínimas bronquiectasias cilíndricas y pequeñas atelectasias segmentarias bilaterales. Leve derrame pericárdico.